TC DE TÓRAX

DESCRIPCIÓN DE HALLAZGOS:
Árbol traqueo-bronquial principal permeable. Opacidades reticulares intralobulillares periféricas, con claro gradiente ápico-basal, asociado a bronquiolectasias y bronquiectasias por tracción. No se observan fenómenos de panalización. Nódulo sólido de 3 mm en el segmento anterior del LSD. Corazón de tamaño normal. No se observa derrame pericárdico. Grandes vasos mediastínicos de trayecto y calibre normales. Calcificaciones parietales de aorta y sus ramas coronarias Linfonodo mediastínicos sin cambios. No se observa derrame pleural Fracturas costales antiguas desde la 4ª a la 8ª costilla izquierdas y de las 6ª y 7ª derechas.

IMPRESIÓN:
Enfermedad pulmonar difusa fibrótica con discreta progresión al comparar con examen previo.